TC de tórax

Hallazgos:
Adecuado contraste de la arteria pulmonar y sus ramas, no se identifica defectos de llene sugerentes de trombos. El tronco arteria pulmonar está dilatado, mide 32 mm. Aorta torácica permeable y de calibre conservado. Corazón de tamaño normal. Moderado a extenso derrame pericárdico, con bolsillo anterior de 21 mm, el derrame presenta densidad discretamente mayor que la del agua. Adenopatías mediastínicas de menor tamaño, sin embargo, su lugar se observa un tejido con densidad partes blandas, que rodea el segmento distal de la tráquea, la carina y los hilios pulmonares, determinando disminución de calibre de las estructuras broncovasculares. Este tejido está en continuidad con la lesiones centrales broncovasculares del lóbulo inferior derecho, que son de mayor tamaño y se asocian a atelectasia parcial distal. Líquido pleural laminar bilateral, con nódulos pleurales a derecha, no presentes en estudio previo. Han aumentado en número y tamaño los nódulos pulmonares bilaterales, la mayoría son peribroncovasculares, algunos agrupados y asociadas a engrosamiento septal en el segmento apical del lóbulo superior derecho. Esclerosis y fractura por aplastamiento de T8, con leve pérdida de alineación del muro posterior vertebral, no presente en examen previo. Adenopatías cervicales inferiores de mayor tamaño

Impresión diagnóstica:
Sin evidencia tromboembolismo pulmonar. Tejido con densidad partes blandas mediastínico e hiliar bilateral, nódulos pulmonares bilaterales y pleurales derechos, compatibles con progresión de enfermedad. Moderado a extenso derrame pericárdico y leve derrame pleural bilateral. Aplastamiento vertebral dorsal medio.